TOMOGRAFÍA COMPUTADA DE TÓRAX
HALLAZGOS: Arteria pulmonar y sus ramas lobares y segmentarias permeables, de calibre y trayecto conservados. Aorta de trayecto y calibre normales. Arterias bronquiales muy finas. Cavidades cardíacas de características habituales. Disminucion de la densidad de pool sanguineo, compatible com anemia. No observo linfonodos mediastinicos aumentados de tamaño. Tráquea y bronquios principales permeables. Pulmones bien expandidos, Se observa opacidades difusas en vidrio esmerilado, principalmente lóbulo medio derecho, de leve menor densidad que en estudio previo. No se ve lesiones cavitadas. Sin signos de derrame pleural.